TC DE TÓRAX
HALLAZGOS: Árbol tráqueo-bronquial principal permeable. En el parénquima pulmonar no observo masas, existe pequeña imagen nodular de 2 mm en el plano cisural mayor a izquierda. No observo derrame pleural. En el mediastino no se demostró adenopatías, la aorta y arteria pulmonar muestran calibre normal. Corazón de tamaño normal. No hay alteraciones pericárdicas.
IMPRESIÓN: Pequeño nódulo pulmonar no calcificado a izquierda, más probablemente benigno. Resto sin hallazgos significativos.